TOMOGRAFÍA COMPUTADA DE TÓRAX

HALLAZGOS:
Árbol tráqueo-bronquial principal permeable. Grandes vasos mediastínicos de trayecto y calibre normal, con calcificaciones parietales de la aorta. Pulmones bien insuflados, sin imágenes de condensación. Pequeños nódulos pulmonares bilaterales menores de 4 mm. No se observa derrame pleural ni neumotórax. No se observa linfonodos mediastínicos aumentados de tamaño. Corazón de tamaño normal.

IMPRESIÓN DIAGNÓSTICA:
Control de Ca vesicular. Pequeños nódulos pulmonares de naturaleza indeterminada.